INFORME DE TC DE TÓRAX
HALLAZGOS: Árbol traqueo-bronquial principal permeable. Pulmones adecuadamente insuflados. Focos de condensación basales posteriores bilaterales y tenues áreas en vidrio esmerilado de distribución periférica de todos los lóbulos pulmonares y peribroncovascular basal izquierda. Superficies pleurales y pericardio sin alteraciones. Corazón de tamaño normal. Grandes vasos mediastínicos de trayecto y calibre normales. No se observan linfonodos mediastínicos aumentados de tamaño. Esqueleto torácico sin lesiones traumáticas ni de aspecto agresivo. Clips quirúrgicos en lecho vesicular.
IMPRESIÓN DIAGNÓSTICA: Hallazgos altamente sugerente de neumonía SARS COV 2.